Tomografía computada de tórax

Hallazgos:
Examen técnicamente adecuado con adecuada opacificación de la arteria pulmonar y de sus ramas. Múltiples defectos de llene central y dilatación vascular en el árbol arterial pulmonar compatibles con trombos, que comprometen la rama principal izquierda desde su bifurcación con extensión hacia las ramas lobares, segmentarias y algunas subsegmentarias del campo pulmonar izquierdo. En el campo pulmonar derecho existe compromiso desde el origen de la ramas lobar del lóbulo superior e interlobar, con extensión hacia las ramas segmentarias y subsegmentarias. El tronco de la arteria pulmonar se encuentra dilatado, mide 34 mm. Dilatación de de cavidades derechas, con signos de repermeabilización del foramen oval, que puede ser por sobrecarga. Relación VD/VI mayor a 1. Aorta torácica de calibre normal, con algunas calcificaciones parietales. No se identifica derrame pleural. Mínima cantidad de líquido pericárdico. Árbol traqueobronquial principal permeable. Pequeño foco de condensación periférico en el segmento superior del lóbulo inferior izquierdo en relación a la cisura. También se identifican otros pequeños focos de opacidad en vidrio esmerilado mal definidos perihiliares bilaterales, posiblemente de origen congestivo. No se observan linfonodos mediastínicos aumentados de tamaño. No se observan lesiones óseas de aspecto agresivo. Cambios degenerativos de columna dorsal.

Impresión:
Tromboembolismo pulmonar central y segmentario bilateral de aspecto agudo, con alta carga embólica y signos de sobrecarga ventricular derecha. Dilatación del tronco la arteria pulmonar. Signos de congestión pulmonar. Pequeño foco de condensación en segmento superior del lóbulo inferior izquierdo, que pudiera ser de origen congestivo o un infarto inicial. Ateromatosis aórtica.